Descripción de hallazgos: Tráquea y bronquios principales permeables, de calibre normal y sin lesiones. En el parénquima no se observan nódulos, focos de condensación ni signo de sangramiento pulmonar. En el lóbulo inferior izquierdo se visualiza un quiste aislado, de pared fina, de 2 cm. de diámetro. Grandes vasos de configuración y calibre conservado. Ateromatosis aórtica. Corazón de tamaño normal. Linfonodos hiliares y mediastínicos sin alteraciones. Nódulo tiroídeo derecho de 3 x 2.5 cm. En el cuerpo vertebral de T10 se observa un hemangioma.
Impresión: Quiste pulmonar en el lóbulo inferior izquierdo, aislado. Ateromatosis aórtica. Nódulo tiroídeo derecho.